Informe de TC de tórax

Hallazgos:
Tráquea y bronquios principales permeables. Disminución significativa de extensión y densidad de los focos parcheados de vidrio esmerilado y las condensaciones multilobares bilaterales, persistiendo tenues opacidades en vidrio esmerilado parcheadas, de predominio peribroncovascular, bilateral y difuso. Retículo de predominio periférico y bandas parenquimatosas en lóbulos superiores, que determinan bronquiectasias y bronquielectasias por tracción. Nódulo subsólido de 2 mm en el segmento lateral del lóbulo medio (imagen 148), de similar tamaño y menor densidad. No se observa derrame pleural ni pericárdico. Corazón de tamaño normal. Grandes vasos mediastínicos de calibre conservado. Placas de ateroma calcificadas aórticas. Menor tamaño de adenopatía paratraqueal derecha, mide 7 mm (previo 12 mm). No se observan lesiones óseas de aspecto agresivo. Lesión focal hipodensa en LHD de similar tamaño.

Impresión:
Significativa regresión en extensión y densidad de los focos neumónicos bilaterales, persistiendo opacidades residuales y elementos fibróticos que pudiesen ser aún en parte reversibles. Menor tamaño de las adenopatías mediastínicas. Resto sin cambios significativos que consignar.